TC de tórax

Hallazgos:
Árbol tráqueo-bronquial principal permeable. Grandes vasos mediastínicos de trayecto y calibre normal. Pulmones bien insuflados, sin imágenes de condensación. Bandas atelectásicas subsegmentarias en el lóbulo medio y basal izquierda. Nódulo de 3 mm en segmento apical del lóbulo superior derecho. Nódulo de 3 mm en el segmento lateral y otro de 5 mm en el segmento basal posterior del lóbulo inferior derecho. No se observa derrame pleural. No se observa linfonodos mediastínicos aumentados de tamaño. Corazón de tamaño normal.

Impresión:
Nódulos pulmonares derechos, de naturaleza indeterminada, sin cambios significativos respecto a examen de agosto del 2011. Bandas atelectásicas subsegmentarias en el lóbulo medio y basal izquierda.